INFORME DE TC DE TÓRAX

ANTECEDENTES CLÍNICOS:
Asma de difícil control, sospecha de ABPA. Se compara con tomografía de junio de 2017.

HALLAZGOS:
Vía aérea principal permeable, con algunas secreciones en la tráquea y bronquios fuentes. Engrosamiento parietal bronquial difuso, discretamente mayor que en examen previo. Algunas impactaciones mucosas de la vía aérea distal. Leve dilatación bronquial cilíndrica en lóbulos inferiores. No se observa focos de condensación ni nódulos pulmonares sospechosos. Se ha resuelto el foco de vidrio esmerilado del lóbulo superior izquierdo. Escasos micronódulos centrolobulillares periféricos de predominio en el pulmón derecho. Superficie pleural lisa, sin derrame. Grandes vasos mediastínicos calibre normal. Corazón de tamaño normal, no se observa derrame pericárdico. Linfonodos mediastínicos e hiliares de tamaño conservado. Esqueleto torácico sin lesiones destructivas. Pequeñas imágenes hipodensas hepáticas de aspecto quístico.

IMPRESIÓN DIAGNÓSTICA:
Leve aumento de los signos inflamatorios bronquiales bilaterales.